Informe de TC de tórax

Antecedentes clínicos:
Aneurisma de aorta abdominal.

Descripción de hallazgos:
Aorta torácica trayecto y calibre conservado. La aorta ascendente mide 34 mm y la descendente 31 mm. Placas de ateroma principalmente en el cayado y aorta descendente, algunas de ellas gruesas y de contorno irregular. En el tercio medio de la aorta ascendente se observa una placa ulcerada. Troncos supraaórticos permeables. Placa de ateroma en el origen de la arteria subclavia izquierda que determina estenosis leve. Extensa ateromatosis coronaria. Arteria pulmonar de calibre conservado. Corazón normal. Linfonodos mediastínicos e hiliares de tamaño normal. Esófago sin alteraciones. Tráquea y bronquios permeables de calibre conservado. Banda atelectásicas - residuales bilaterales. Pleura normal. Cambios degenerativos de columna dorsal.

Impresión:
Sin evidencia de dilatación de aorta torácica. Aterosclerosis aortica y coronaria. Placas de ateroma aórtica complejas, una de ellas ulcerada.